TC de tórax
Descripción de hallazgos: Examen técnicamente adecuado, con buena opacificación de la arteria pulmonar y sus ramas. Se identifican multiples defectos de llene asociados a dilatación de arterias bronquiales segmentarias para ambos lóbulos inferiores y para el segmento lateral del lóbulo medio, compatibles con trombos agudos. Tronco de la arteria pulmonar de 26 mm de diámetro. Cámara cardiaca derecha con valor en el l{imite superior. Resto de grandes vasos mediastínicos sin alteraciones. No se observan linfonodos mediastínicos aumentados de tamaño. Superficies pleurales y pericardio sin alteraciones. Árbol traqueo-bronquial principal permeable. Atelectasias subsegmentarias bibasales. No se observan imágenes de condensación ni nódulos sospechosos. Esqueleto torácico sin lesiones óseas traumáticas ni destructivas.. Lesion focal hipodensa del segmento VIII hepático de 9 mm aparentemente quística. Clips quirúrgicos en lecho vesicular.
Impresión diagnóstica: Signos de tromboembolismo pulmonar agudo segmentario bilateral con cámara derecha con diámetro en el límite superior de la normalidad.